Tomografía computada de tórax
Descripción de hallazgos: Vía aérea principal permeable. No se observan imágenes de condensación. Nódulo de 4 mm en el segmento apical del lóbulo superior derecho, sin cambios. Nódulo de 3 mm paracisural derecho, sin variaciones No se observa derrame pleural ni neumotórax. Grandes vasos mediastínicos de trayecto y calibre conservados. Corazón de tamaño normal.Calcificaciones parietales aórticas y en arterias coronarias. Linfonodos mediastínicos de tamaño normal.
Impresión: Nódulos pulmonares pequeños derechos estables en tamaño. Ateromatosis cálcica aórtica y de arterias coronarias.